TC de tórax

Hallazgos:
Tráquea y bronquios principales permeables. Han disminuido significativamente las opacidades en vidrio esmerilado visibles en exámenes anteriores, sólo persisten algunas tenues de distribución peribronquial. No se han agregado focos de condensación. Grandes vasos y corazón sin cambios.

Impresión:
Control de hemorragia alveolar con significativa disminución de las alteraciones pulmonares visualizadas en estudios previos.